Tomografía computada de tórax
Hallazgos: Examen limitado por artefacto de movimiento respiratorio y adquisición en espiración. Traqueal permeable, de paredes engrosadas. Los bronquios principales se encuentran permeables aunque colapsados casi completamente. Extenso derrame pleural derecho y moderado a izquierda, ambos con densidad cercana al agua y sin signos de organización. Placas pleurales calcificadas bilaterales, mayores a derecha, con compromiso bilateral de la pleura diafragmática. El derrame determina atelectasia completa del lóbulo inferior derecho y de gran parte del lóbulo superior derecho, lóbulo medio y lóbulo inferior izquierdo. Condensación nodular periférica en el segmento anterior del lóbulo superior izquierdo, de aproximadamente 29 mm en su diámetro mayor en el plano axial, se acompaña de otros pequeños focos y nódulos satélite. Grandes vasos mediastínicos de calibre conservado. Extensas calcificaciones parietales aórticas y en troncos supraaórticos. Corazón de tamaño conservado. Mínima cantidad de líquido pericárdico. Calcificaciones en arterias coronarias. Calcificación de la superficie pericárdica adyacente a la base del VI. Linfonodos subaórticos, hiliares y paratraqueales inferiores izquierdos aumentados de tamaño hasta 13 mm. Secuelas de fracturas costales bilaterales. Cambios degenerativos vertebrales extensos, con acuñamiento y fusión parcial de cuerpos dorsolumbares. Posible rasgo de fractura antigua de la glenoides derecha. Sonda enteral avanzada a estómago. Stent en el segmento proximal de la arteria renal derecha. Riñones atróficos. Nódulo hipodenso de aspecto quístico en el riñón izquierdo, de 32 mm.
Impresión: Extenso derrame pleural derecho y moderado izquierda. Placas pleurales calcificadas bilaterales, compatibles con enfermedad pleural relacionada a asbesto. Condensación nodular del lóbulo superior izquierdo, que puede ser de origen inflamatorio o neoplásico. Adenopatías mediastínicas e hiliares izquierdas. Ateromatosis aortocoronaria.